Informe de TC de tórax

Descripción de hallazgos:
Marcada depresión de la pared anterior del torax, dada principalmente por el desplazamiento hacia posterior del esternón, de mayor magnitud en su tercio caudal, determina un leve a moderado desplazamiento del corazón hacia la izquierda, tráquea en línea media. Presenta un índice de Haller de 3,27 en la zona más comprometida. Árbol traqueo-bronquial principal permeable. Pulmones adecuadamente insuflados, sin imágenes de condensación ni nódulos. Superficies pleurales y pericardio sin alteraciones. Corazón de tamaño normal. Grandes vasos mediastínicos de trayecto y calibre normales. No se observan linfonodos mediastínicos aumentados de tamaño. Esqueleto torácico sin lesiones traumáticas ni infiltrativas evidentes.

Impresión diagnóstica:
Pectus excavatum con índice de Haller de 3,27.